Informe de TC de tórax
Hallazgos: Tráquea y bronquios permeables, de calibre conservado. Enfisema centrilobulillar y paraseptal bilateral con bulas en lóbulos inferiores y lóbulo medio. Nódulo de 7 mm. en el lóbulo superior derecho , estable. No se observan focos de condensación. No se observa derrame pleural. Grandes vasos de trayecto y calibre conservado. Placas de ateroma calcificadas parietales aórticas y de arterias coronarias. Corazón de tamaño normal. Linfonodos hiliares y mediastínicos en rangos normales. Cambios degenerativos de la columna dorsal.
Impresión: Nódulo pulmonar en el lóbulo superior derecho estable, con respecto a tomografía de noviembre de 2012. Enfisema pulmonar. Ateromatosis cálcica de la aorta y de arterias coronarias.